TOMOGRAFÍA COMPUTADA DE TÓRAX

DESCRIPCIÓN DE HALLAZGOS:
Árbol traqueo-bronquial principal permeable. Pulmones sin imágenes de condensación. Nódulo sólido subpleural de 7 mm en segmento lateral del LM (imagen 204) y de 6 mm en el segmento basal lateral del LII (imagen 244), sin cambios. No se identifica derrame pleural ni neumotórax. Corazón de tamaño normal. Pericardio sin alteraciones. Grandes vasos mediastínicos de trayecto y calibre normales. No se observa linfonodos mediastínicos aumentados de tamaño. No se observa lesiones óseas infiltrativas. Pequeña hernia diafragmática posterior izquierda, con contenido adiposo. Hernia hiatal por deslizamiento. Tiroides aumentada de tamaño.

IMPRESIÓN DIAGNÓSTICA:
Estabilidad en el tamaño de los nódulos pulmonares bilaterales, inespecíficos. Pequeña hernia hiatal por deslizamiento. Bocio.